TC de tórax
Hallazgos: Árbol traqueo-bronquial principal permeable, con secreciones a nivel de tráquea. Aéreas de retículo y panalización subpleural de predominio posterior con gradiente ápico-caudal, asociado a bronquiectasias por tracción. no se observan signos sospechosos de hemorragia alveolar. No observo focos de condensación ni nódulos de aspecto sospechoso. Superficies pleurales sin alteraciones. Grandes vasos mediastínicos de calibre normal. Ateromatosis aórtica, coronaria y de vasos supraaórticos. Corazón de tamaño normal. Leve derrame pericárdico. No observo linfonodos aumentados de tamaño. Espondilosis dorsal multisegmentaria. No observo lesiones óseas de aspecto agresivo. Fracturas costales izquierdas antiguas.
Impresión diagnóstica: Enfermedad pulmonar difusa fibrosante que puede estar en contexto de una enfermedad intersticial relacionada a vasculitis. Leve derrame pericárdico. Ateromatosis aórtica, coronaria y vasos supraaórticos.